Tomografía computada de tórax

Antecedentes:
Mucormicosis operada.

Hallazgos:
Tráquea y bronquios principales permeable. Densidades lineales irregulares de aspecto cicatricial en ambos lóbulos superiores. No se observa foco de condensación pulmonar. Estructuras vasculares mediastínicas de trayecto y calibre normales. No se observa linfonodos mediastínicos aumentado de tamaño. Corazón de tamaño normal. Pericardio fino. No se observa derrame pleural.